Informe de TC de tórax

Hallazgos:
Artefacto de movimiento que limita la calidad de este estudio, en estas condiciones. Árbol traqueo-bronquial principal permeable. Bronquiectasias y bronquioloectasias bilaterales. Opacidades reticulares subpleurales bilaterales de mayor cuantía bibasales, sin panalización, con algunas opacidades en vidrio esmerilado, también de predominio bibasales. Engrosamiento intersticial difusa bilateral. No se observan imágenes de condensación. Dos pequeños quistes subpleurales basales posteriores derechos de hasta 10 mm. Nódulo subsólido de 5 mm en el segmento anterior del lóbulo superior derecho (imagen 98). Mínimo derrame pleural derecho. Pericardio sin alteraciones. Cardiomegalia global. Grandes vasos mediastínicos de trayecto y calibre normales. Placas de ateroma parcialmente calcificado del arco aórtico, anillo valvular aórtico, vasos supraaórticos y arterias coronarias. No se observan linfonodos mediastínicos aumentados de tamaño. Secuelas de fractura del aspecto anterior del tercer y cuarto arco costal a izquierda. Espondilosis multisegmentaria.

Impresión:
Enfermedad pulmonar intersticial difusa con elementos de fibrosis, con algunas opacidades en vidrio esmerilado, ¿sobreinfección? Pequeño nódulo sólido pulmonar derecho, indeterminado. Signos de congestión pulmonar. Cardiomegalia global. Leve derrame pleural derecho. Ateromatosis aortocoronaria y de vasos supraaórticos.